Antecedentes clínicos: AR. Obs tromboembolismo pulmonar.
Hallazgos: El territorio vascular pulmonar no se observan defectos de llene que sugieran trombos. El tronco de la arteria pulmonar es de calibre normal, mide 28 mm. Corazón de tamaño normal. La relación VD - VI es menor de 1. Aorta torácica de trayecto y calibre conservado, con placas de ateroma. Aterosclerosis coronaria. No se observan adenopatías mediastínicas o hiliares. Tráquea y bronquios permeables. Engrosamiento bronquial bilateral mayor en el lóbulo inferior y secreciones bronquiales. Dilatación bronquial cilíndrica en segmento basales de ambos lóbulos inferiores, más destacado en las regiones mediales. Quistes del espacio aéreo, el mayor de ellos en el lóbulo superior derecho de 4 cm. Numerosos pequeños nódulos pulmonares centrolobulillares periféricos en los segmentos basales. Focos de condensación y vidrio esmerilado peribronquial bilateral de predominio en los lóbulos superiores. No se observa derrame pleural.
Impresión: No se observan signos de tromboembolismo pulmonar. Signos inflamatorios bronquiales, peribronquiales y de bronquiolitis infecciosa. Dilatación bronquial basal bilateral.